INFORME DE TC DE TÓRAX
HALLAZGOS: Tráquea y bronquios de calibre normal, permanecen permeables. Escasas secreciones traqueobronquiales. Bronquiectasias cilíndricas en el segmento medial del lóbulo medio. No se han agregado lesiones nodulares pulmonares ni áreas de condensación. No hay evidencia derrame pleural. Corazón de tamaño y configuración normales. Arteria pulmonar de calibre normal. Aorta de calibre y trayecto normales. Secuela de trombosis venosa yugular interna derecha. No se han agregado adenopatías en el mediastino. Pequeña adenopatía hiliar derecha, sin cambios Persiste sin cambios tejido tímico y lesión quística de 18 mm en su espesor en el mediastino anterior. No se identifica lesiones óseas destructivas.
IMPRESIÓN: Examen sin variaciones significativas respecto del control tomográfico previo del 23 de febrero del 2018.